Informe de TC de tórax
Descripción de hallazgos: Tráquea y bronquios permeables, de calibre normal. En el parénquima pulmonar se observan numerosos nódulos pulmonares de pequeño tamaño, el mayor de ellos de 5 mm ubicado en el segmento basal anterior del lóbulo inferior derecho. No se observan focos de condensación. Superficies pleurales normales. Grandes vasos de trayecto y calibre conservado. Calcificaciones parietales aórticas. Corazón de tamaño normal. Linfonodos mediastínicos de tamaño límite (10 mm.). Adenopatías esofágicas inferiores, la mayor de ellas de 8 mm.
Impresión: Numerosos nódulos pulmonares bilaterales que pueden corresponder a lesiones secundarias. Adenopatías peri-esofágicas.